HALLAZGOS:
Examen técnicamente adecuado, con buena opacificación de la arteria pulmonar y sus ramas. No se observan defectos de llene en el árbol arterial pulmonar compatibles con trombos. Tronco de la arteria pulmonar de 23 mm de diámetro. Cámaras cardiacas de tamaño conservado, con relación VD/VI < 1. Signos de trombosis de la arteria subclavia izquierda, con falta de flujo visible en la arteria axilar y en el By Pass axilo femoral izquierdo. Restantes grandes vasos mediastínicos sin alteraciones. No se observan linfonodos mediastínicos aumentados de tamaño. Superficies pleurales y pericardio sin alteraciones. Árbol traqueo-bronquial principal permeable, con algunas secreciones a nivel traqueal. Campos pulmonares con bandas atelectasicas bibasales y opacidades en vidrio esmerilado a este nivel, sin imágenes de condensación ni nódulos sospechosos. Esqueleto torácico sin lesiones traumáticas ni infiltrativas evidentes.

IMPRESIÓN DIAGNÓSTICA:
Examen sin evidencias de tromboembolismo pulmonar. Signos de trombosis de la arteria subclavia y axilar izquierdas, con falta de permeabilidad del By Pass axilo femoral.